TC DE TÓRAX
HALLAZGOS: Árbol traqueo-bronquial principal permeable. Discreto engrosamiento bronquial en lóbulos inferiores. Ascenso del hemidiafragma izquierdo y finas bandas atelectásicas basales ipsilaterales. Adherencia pleural diafragmática izquierda. No se observan imágenes de condensación. Tenues opacidades lineales bibasales de predominio en segmentos posteriores, inespecíficas. Opacidad nodular subsólida en lóbulo medio de 5 mm (imagen 147) Tenue enfisema pulmonar apical bilateral. Nódulo calcificado en lóbulo inferior izquierdo, benigno. Grandes vasos mediastínicas de trayecto y calibre normales. Pericardio sin alteraciones. No se observan derrame pleural. Corazón de tamaño normal. No se observan adenopatías mediastínicas. Esqueleto torácico sin lesiones destructivas ni infiltrativas.
IMPRESIÓN DIAGNÓSTICA: Leve enfisema pulmonar.